TOMOGRAFÍA COMPUTADA DE TÓRAX
Antecedente clínicos de síndrome febril. Inmunodepresión farmacológica. Aplasia medular. Hallazgos Tráquea y bronquios de calibre normal, permeables. No se identifican lesiones nodulares pulmonares ni áreas de condensación ni nódulos mayores de 3 mm. Banda atelectásica en segmento basal posterior del lóbulo inferior derecho. No se observa derrame pleural. Corazón de tamaño normal. Signos de anemia, con mayor densidad miocárdica relativa. Arteria pulmonar de calibre normal. Aorta de calibre y trayecto normal, con placa ateroma calcificadas en cayado. Vena cava superior permeable. No se identifican adenopatías en mediastino ni axilares. Pared del tórax continua. Prótesis mamarias bilaterales. Colección periprotésica a derecha. No se identifican lesiones óseas destructivas. Material de osteosíntesis en cabeza humeral derecha.
IMPRESIÓN DIAGNÓSTICA: Examen sin hallazgos sugerentes de un compromiso infeccioso en el tórax. Ateromatosis aórtica. Signos tomográficos de anemia.